Hallazgos: Árbol traqueo-bronquial principal permeable. Atelectasias subsegmentarias bibasales y lingular inferior, y atelectasia parcial del lóbulo medio. Pulmones sin imágenes de condensación. Ascenso del hemidiafragma derecho. Persisten los nódulos en vidrio esmerilado en el pulmón derecho, destacando los del segmento apical del LSD de 6 y 9 mm (imágenes 59 y 94), en el segmento superior del LID de 7 mm (imagen 145), sin cambios respecto a estudio previo. Mínimo derrame pleural bilateral asociado a atelectasia basal derecha pasiva. Corazón de tamaño normal. Leve derrame pericárdico. Grandes vasos mediastínicos de trayecto y calibre normales. Ateromatosis calcificada aórtica leve. Persisten los linfonodos paratraqueales bilaterales y subcarinales de hasta 8 mm e hiliar derecho de 7 mm, sin cambios significativos. Espondilosis dorsal. No se observa lesión ósea traumática ni destructiva. Nódulo tiroideo de 24 mm en el lóbulo izquierdo, sin cambios. Reservorio en región pectoral izquierda con catéter con extremo distal en vena braquiocefalica izquierda.
Impresión: Mínimo derrame pleural bilateral. Pequeños nódulos pulmonares subsólidos, estables en tamaño.